Tomografía computada de tórax

Antecedentes:
CA de recto operado en año 2011. Control.

Hallazgos:
Tráquea y bronquios permeables, de calibre normal. Parénquima pulmonar sin focos de condensación ni nódulos sospechosos. Superficies pleurales normales, sin derrame. Corazón y grandes vasos mediastínicos de aspecto tomográfico conservado. Linfonodos mediastínicos sin cambios al comparar con estudio previo. Pequeños nódulos tiroideos. No se observan lesiones óseas.

Impresión diagnóstica:
Examen sin hallazgos sugerentes de diseminación secundaria en el tórax.